Informe de TC de tórax
Hallazgos: Árbol traqueo-bronquial principal permeable, con engrosamiento de las paredes bronquiales y secreciones en bronquios principales. Pulmones sin imágenes de condensación. Nódulo pulmonar de 6 mm en el segmento lateral del lóbulo medio (imagen 241). Área de retículo subpleural en el aspecto anterior del lóbulo medio, con escasas bronquielectasias por tracción, sin panal ni otras alteraciones asociadas. Superficies pleurales y pericardio sin alteraciones. Corazón de tamaño normal. Grandes vasos mediastínicos de trayecto y calibre normales. Placas ateromatosas calcificadas aórticas y de vasos supraaórticos. No se observa linfonodos mediastínicos aumentados de tamaño. Esqueleto torácico sin lesiones evidentes.
Impresión diagnóstica: Pequeña área de fibrosis focal en el lóbulo medio, inespecífica. Nódulo pulmonar del lóbulo medio, de naturaleza indeterminada. Leve ateromatosis aórtica.